HALLAZGOS: Vía aérea principal permeable. No se observa focos de condensación. Pequeño nódulo pulmonar de 4 mm en la língula (imagen 112), de 5 mm en el segmento basal lateral del lóbulo inferior izquierdo (imagen 181) y de 6 mm en los segmentos basal anterior y basal lateral del lóbulo inferior derecho (imagen 136 y 124), todos sin cambios. No han aparecido otros nódulos. Vidrio esmerilado periférico en el lóbulo inferior derecho y, en menor medida, en el lóbulo inferior izquierdo, que persiste en adquisición en prono. No se observa derrame pleural. Grandes vasos mediastínicos permeables y de calibre conservado. Corazón de tamaño normal. No se observa derrame pericárdico. No se observa adenopatías. No se identifica lesiones óseas traumáticas o infiltrativas.
IMPRESIÓN: Pequeños nódulos pulmonares sin cambios. Vidrio esmerilado periférico en lóbulos inferiores, inespecífico, que puede traducir enfermedad pulmonar difusa inicial.